DESCRIPCIÓN DE HALLAZGOS:
Tráquea y bronquios fuentes permeables. Bronquiectasias y bronquiolectasias por tracción de predominio periférico y basal asociadas a retículo intralobulillar y algunas áreas de panalización. Enfisema paraseptal sustancial y leve enfisema centroacinar. Gran masa sólida de contornos parcialmente definidos, de aproximadamente 80 x 65 x 95 mm en sus ejes mayores, centrada en el lóbulo superior izquierdo con áreas hipodensas en su espesor, que invade el pericardio superior y el arco anterior de la cuarta costilla, además oblitera el bronquio lobar del LSI y amputa la arteria pulmonar y la vena pulmonar superior izquierdas. Además engloba la arteria pulmonar principal izquierda y contacta en aproximadamente un 25% del perímetro de la circunferencia la aorta descendente. También se identifica varios nódulos pulmonares sólidos bilaterales de distribución aleatoria, el mayor en relación a la cisura mayor izquierda, de 16 mm. Leve derrame pleural izquierdo y algunos nódulos en la superficie pleural. Adenopatías mediastínicas e hiliares bilaterales, algunas de ellas con centro hipodenso y de mayor tamaño a izquierda donde forman conglomerados de hasta 44 mm de diámetro mayor, otros conglomerados también se observan a nivel prevascular, los que comprimen la vena innominada. Adenopatía supraclavicular izquierda de 15 mm. Tronco de la arteria pulmonar de calibre normal. Aorta y arterias coronarias con placas de ateroma parcialmente calcificadas. Corazón de tamaño normal. Esqueleto torácico sin lesiones traumáticas. Focos escleróticos en al menos 3 cuerpos vertebrales, los de mayor tamaño en D4 y D11. Tejidos de partes blandas paravertebrales múltiples en columna dorsal, a nivel de T3 y T11 con compromiso del canal raquídeo. imágenes pequeñas osteolíticas en el borde inferior de la escápula derecha, inespecíficas. Múltiples lesiones focales hepáticas hipovasculares, nódulo suprarrenal derecho sólido y nódulo peritoneal izquierdo, de aspecto secundario. Nódulo hipodenso renal derecho cortical de 13 mm.

IMPRESIÓN:
Masa pulmonar de lóbulo superior izquierdo, de aspecto neoplásico, con extensión hiliar, mediastínica y a la pared torácica, según lo descrito. Nódulos pulmonares bilaterales, adenopatías hiliares y mediastínicas bilaterales y supraclavicular izquierda, compatibles con implantes secundarios. Leve derrame pleural izquierdo. Focos escleróticos en columna vertebral y masas de partes blandas paravertebrales con compromiso del canal raquídeo, de aspecto secundario. Signos de enfermedad pulmonar intersticial difusa con patrón típico de UIP. Enfisema pulmonar. Ateromatosis aortocoronaria.